Hallazgos: Árbol traqueo-bronquial principal permeable. Pulmones de volumen normal. Enfisema moderado, homogéneo, de distribución preferente paraseptal. Opacidades parcheadas mal delimitadas en vidrio esmerilado de predominio basal. Dichas alteraciones permanecen estables al comparar con estudio previo. Nódulo en vidrio esmerilado en la língula de 12 mm (imagen 160), no visible en estudio prévio. Nódulos de entre 4 y 7 mm en LID (imagen 224, 191, 206). Nódulo paracisural izquierdo de 4mm (imagen 142). Nódulo apicoposterior izquierdo de 4mm (imagen 77). Nódulo en LSD de 3 mm (imagen 86). Estos nódulos descritos no han variado respecto a control previo. Leve dilatación cilíndrica de bronquios segmentarios del lóbulo inferior izquierdo. Superficies pleurales y pericardio sin alteraciones. Corazón de tamaño normal. Dilatación aórtica leve de aorta descendente, sin cambios. Resto de vasos mediastínicos de trayecto y calibre normales. Calcificaciones parietales aorto-coronarias. No se observan linfonodos mediastínicos aumentados de tamaño. Esqueleto torácico sin lesiones traumáticas ni destructivas. Lesión focal hepática hipodensa de densidad quistica de 35 mm, sin cambios.
Impresión diagnóstica: Enfisema pulmonar asociado a enfermedad intersticial por tabaco. Nódulo en vidrio esmerilado del lóbulo superior izquierdo, no visible en estudio previo, se sugiere controlar con tomografía computada de baja dosis tres a seis meses para valorar evolutividad. Nódulos sólidos bilaterales estables.